Hallazgos:
Árbol traqueobronquial principal permeable. No se identifican focos de condensación ni nódulos pulmonares de aspecto sospechoso. Tenues focos en vidrio esmerilado en lóbulo medio y língula. Banda atelectásica en la língula. Superficies pleurales y pericardio sin alteraciones. Corazón de tamaño normal. Grandes vasos mediastínicos de trayecto de calibre normal. No se identifican linfonodos mediastínicos mayores de 10 mm. No se observan lesiones óseas de aspecto agresivo. Tiroides aumentada de tamaño, forma difusa.

Impresión:
Tenues focos en vidrio esmerilado bilaterales, que por este contexto enfermedad inflamatoria - Infeccioso. Bocio difuso.